TC de tórax

Descripción de hallazgos:
Tráquea y bronquios principales de calibre conservado y permeables. En el lumen de un bronquio subsegmentario posterior del lobulo superior derecho se observa pequeñas imágenes nodulares calcicas compatibles con bronquiolitos. Aorta de calibre conservado, con algunas placas de ateromatosis cálcica. Tronco de arteria pulmonar y vasos supraaórticos de calibre conservado. Corazón de tamaño normal. Parénquima pulmonar con densidad conservada. Dos nódulos calcificados de base pleural en el pulmón derecho, el mayor de ellos de 13 mm en el segmento lateral del lóbulo inferior derecho. Nódulo calcificado en el segmento superior del lóbulo inferior derecho de 5 mm de diámetro. Linfonodos calcificados hiliares derechos. No se observan focos de condensación ni derrame pleural. Imágenes cicatriciales apicales derechas. En los cortes abdominales altos se observan lesiones hipodensas hepáticas de aspecto quístico.

Impresión:
Nódulos calcificados pulmonares derechos de aspecto benigno. Bronquiolitos en el segmento posterior del lobulo superior derecho. Lesiones hipodensas hepáticas de aspecto quístico que se sugiere estudiar en forma dirigida.